TOMOGRAFÍA COMPUTADA DE TÓRAX

HALLAZGOS:
Tráquea y bronquios principales permeables, de calibre normal. Parénquima pulmonar de estructura normal sin focos de condensación ni nódulos pulmonares mayores de 3 mm. No se observa derrame pleural. Grandes vasos de trayecto normal. La aorta ascendente mide 28 mm y la descendente 22 mm. El tronco de la arteria pulmonar mide 28 mm. Corazón de tamaño normal. Pericardio sin alteraciones. Linfonodos mediastínicos, hiliares y parietales normales.

IMPRESIÓN:
Examen sin hallazgos de significado patológico.